TC de tórax

Descripción de hallazgos:
Cambios postquirúrgicos de reparación aneurisma de aorta torácica descendente y abdominal con prótesis tubular. Cambios de aspecto inflamatorio periaórtico, identificando en aorta abdominal infrarrenal contenido hiperdenso y algunas burbujas de gas adyacentes a la aspecto lateral izquierdo de la aorta, que puede corresponder a contenido hemático o material de hemostasia - parches. Leves neumotórax izquierdo, neumo retroperitoneo y enfisema de las partes blandas de la pared toracoabdominal izquierda, como cambios postquirúrgicos esperables. Toracotomía izquierda con suturas metálicas continuas. Existe otro acceso torácico dorsal con mínimo enfisema subcutáneo en el trayecto. Dos tubos de drenaje pleural, con extremos distales en la región anterosuperior y posteroinferior del espacio pleural. Vía aérea central permeable. Tubo traqueal con extremo distal a 40 mm de la carina. Derrame pleural bilateral moderado a derecha y leve izquierdo. Imágenes de atelectasia-condensación en ambos lóbulos inferiores, mayor a derecha. Atelectasias subsegmentarias de aspecto posterior de lóbulos superiores, media y língula. Corazón de tamaño normal. No se identifica derrame pericárdico. No se identifican adenopatías mediastínicas. Catéteres venosos, dos yugulares derechos con extremos distales en vena cava superior y uno yugular izquierdo con extremo distal improntando la pared del tronco braquiocefálico.

Impresión:
Control de reparación de aneurisma aórtico tóraco-abdominal, sin signos de complicación en el segmento torácico. Cambios inflamatorios periaórticos, leves neumotórax izquierdo, neumo-retroperitoneo y enfisema de las partes blandas de la pared toracoabdominal, como hallazgos postquirúrgicos. Derrame pleural bilateral, asociado a atelectasias-condensaciones de ambos lóbulos inferiores, mayor a derecha.